INFORME DE TC DE TÓRAX
DESCRIPCIÓN DE HALLAZGOS: Tráquea y bronquios fuentes permeables, con algunas secreciones en el lumen. Examen limitado por artefactos de movimiento respiratorio. Tubo traqueal con extremo a 49 mm de la carina. Persisten los focos de condensación de los lóbulos inferiores, sin cambios significativos. Han aparecido algunas opacidades alveolares nodulares en el segmento ápico-posterior del lóbulo superior izquierdo y las opacidades en vidrio esmerilado y nodulares centrolobulillares del lóbulo superior derecho prácticamente han desaparecido. No se observa derrame pleural. Grandes vasos mediastínicos de calibre y trayecto normales. Corazón de tamaño normal. Catéter yugular derecho con extremo en aurícula derecha. Calcificaciones parietales aórticas. Linfonodos supraclaviculares y mediastínicos menores de 10 mm. No se observa imágenes categóricas de fístulas traqueo-esofágicas. Válvula derivativa con trayecto subcutáneo torácico izquierdo. Acuñamiento de cuerpo vertebral dorsal T7. Fracturas costales izquierdas de aspecto antiguo.
IMPRESIÓN: Hallazgos compatibles con neumonía multifocal según lo descrito.